Informe de TC de tórax
Hallazgos: En el presente control se observa persistencia de trombosis de vena cava superior asociada a circulación colateral venosa de ramas lumbares, mamarias, cervicales y vena acigos, sin cambios significativos con respecto a exámen previo. Pequeño defecto de llene subsegmentario a nivel de rama de arteria pulmonar del segmento basomedial del LID, con signos de recanalización hacia distal. Tronco de la arteria pulmonar mide 21 mm, con relación AD/VD menor a 1. Grandes vasos mediastínicos sin cambios. Vía aérea central permeable. Persiste leve derrame pericárdico de similar cuantía con respecto a examen previo. Se observan adenopatías supraclaviculares y mediastínicas sin cambios significativos. Colección en región axilar derecha de menor tamaño, actualmente mide 40 mm de diámetro. Condensación atelectásica asociada a derrame pleural izquierdo, de similar cuantía que en examen previo. No se observa aparición de nuevos focos de condensación.
Impresión: Tromboembolismo pulmonar subsegmentario en segmento basal medial del lóbulo inferior derecho, sin signos de sobrecarga ventricular in hipertensión pulmonar secundaria. Trombosis venosa de venas yugular interna izquierda, braquiocefalica, azigos y cava superior con extensión a aurícula derecha, sin cambios. Persiste leve derrame pericárdico. Condensación atelectásica asociada a derrame pleural izquierdo, de similar cuantía que en examen previo. Adenopatías axilares, cervicales y mediastínicas, sin cambios. Colección liquida axilar derecha de menor tamaño que en estudio previo.